TOMOGRAFÍA COMPUTADA DE TÓRAX

HALLAZGOS:
Árbol traqueo-bronquial principal permeable, con leve engrosamiento bronquial de predominio perihiliar. Foco de relleno alveolar confluente de en el segmento apicoposterior del lóbulo superior izquierdo asociado a áreas de vidrio esmerilado adyacentes. Leve a moderado de enfisema paraseptal y centrolobulillar de predominio en ambos lóbulos superiores. Nódulo de 3 mm en el segmento anterior del LSI (imagen 22), inespecífico. Mínimo derrame pleural izquierdo. Corazón de tamaño normal. Pericardio sin alteraciones. Grandes vasos mediastínicos de trayecto y calibre normales. Escasa ateromatosis calcificada en el arco aórtico y del origen de la arteria subclavia izquierda. No se observan linfonodos mediastínicos mayores de 10 mm. Esqueleto torácico sin lesiones traumáticas ni infiltrativas evidentes. Nódulo tiroideo izquierdo hipodenso de 6 mm.

IMPRESIÓN:
Foco de condensación ápico-posterior del LSI. Leve a moderado enfisema. Nódulo pulmonar inespecífico. Mínimo derrame pleural izquierdo Escasa ateromatosis aórtica. Nódulo tiroideo hipodenso izquierdo.